Informe de TC de tórax
Hallazgos: Tubo traqueal bien posicionado, secreciones ocupando parte del lumen de la tráquea torácica, bronquios principales permeables. Parénquima pulmonar poco insuflado, condensación atelectásica basal derecha, atelectasias subsegmentarias en lóbulo inferior izquierdo. Atelectasia cicatricial parcial del lóbulo superior izquierdo. Cardiomegalia global, cicatriz adelgazada de pared lateral del VI. Enfermedad severa de arterias coronarias, cambios de cirugía de revascularización miocárdica. Ateromatosis severa difusa de la aorta torácica, dilataciones aneurismáticas de la aorta torácica con trombosis parcial, sin cambios significativos. Sonda enteral por esófago torácico con extremo dirigido al abdomen. Oclusión crónica de la arteria vertebral izquierda. Vías venosas centrales yugular y subclavia derecha, y subclavia izquierda, con extremos distales en vena cava superior. Trombosis parcial no oclusiva de la vena yugular izquierda, sin cambios.
Impresión: Ateromatosis aortocoronaria, secuelas de enfermedad coronaria, cirugía de revascularizacion miocárdica. Ateromatosis de la aorta torácica con oclusión vertebral izquierda y aneurismas de segmento descendente sin mayores cambios. A nivel pulmonar se han agregado condensación atelectásica del lóbulo inferior derecho, y atelectasias subsegmentarias en lóbulo inferior izquierdo. Trombosis yugular izquierda no oclusiva sin cambios.